Tomografía computada de tórax
Hallazgos: Examen técnicamente adecuado, con buena opacificación de la arteria pulmonar y sus ramas. No se observa defectos de llene en el ramas de las arterias pulmonares compatibles con trombos. Tronco de la arteria pulmonar de 36 mm de diámetro. Corazón aumentado de tamaño, a expensas de las aurículas, con relación VD/VI <1. Restantes vasos mediastínicos de trayecto conservado. Ateromatosis aórtica calcificada con placas hipodensas ulceradas en arco aórtico y aorta descendente. Dilatación del arco aórtico hasta 40 mm. Leve derrame pleural bilateral, a derecha de discreta mayor cuantía. Pequeña cantidad de líquido pericárdico. Árbol traqueo-bronquial principal permeable. Opacidades en vidrio esmerilado en segmento anterior y apical del lóbulo superior derecho y superior de la língula, no presentes en estudio previo. Han aumentado las atelectasias subsegmentarias bibasales. No se observa nódulos sospechosos. No se observan lesiones óseas traumáticas ni destructivas. Leve aumento de tamaño de la glándula tiroides. Imagen calcificada en vesícula biliar sugerente de colecistolitiasis.
Impresión: Examen sin evidencia de tromboembolismo pulmonar. Opacidades en vidrio esmerilado en lóbulo superior derecho y língula sugerentes de proceso inflamatorio-infeccioso. Leve derrame pleural bilateral. Atelectasias bibasales. Ateromatosis aórtica. Bocio. Colelitiasis.